Tomografía computada de tórax

Hallazgos:
Árbol traqueo-bronquial principal permeable. Pulmones sin imágenes de condensación ni nódulos sospechosos. Leve fibrosis periostifitaria en el LID, en relación a cambios degenerativos de cuerpos vertebrales dorsales. Escasos cambios fibróticos corticales en lóbulos inferiores. Engrosamiento pleural en forma de placas, parcialmente calcificadas, en el tercio anterior y superior de ambos hemitórax. Pericardio sin alteraciones. Corazón de tamaño normal. Gruesas calcificaciones coronarias y leves en plano valvular aórtico. Se observa algunas calcificaciones en la región sinusal de la raíz aórtica y placas hipodensas en la aorta ascendente. Grandes vasos mediastínicos de trayecto y calibre normales. No se observan linfonodos mediastínicos aumentados de tamaño. Esqueleto torácico sin lesiones traumáticas ni infiltrativas evidentes. Imagen focal hipodensa de 10 mm en segmento hepático VII. Dudoso contenido hiperdenso vesicular, que se sugiere caracterizar con ecografía.

Impresión:
Ateromatosis aortocoronaria. Placas pleurales parcialmente calcificadas en lóbulos superiores, inespecíficas.